Descripción de hallazgos:
Extenso derrame pleural derecho, que determina significativa disminución del volumen pulmonar del hemitórax derecho a expensas de atelectasias parciales de los lóbulos superior derecho y medio, y completa del lóbulo inferior. La superficie pleural derecha, presenta tenues engrosamientos nodulares irregulares, no mayores de 10 mm, no pudiéndose descartar por este método de estudio implantes de localización secundarias de origen neoplásico. Tenues opacidades en vidrio esmerilado en el parénquima residual de lóbulo medio., sin identificarse focos de condensación, nódulos ni masas. Campo pulmonar del hemitórax izquierdo no demuestra alteraciones relevantes. No hay derrame pleural a izquierda Tráquea y bronquios fuentes de trayecto y calibre conservado, permeables. No se observan linfonodos mediastínicos e hiliares mayores de 10 mm. Corazón de tamano normal. Estructuras vasculares mediastínicas de aspecto conservado. Incidentalmente en cortes tomográficos bajos se evidencian signos de dano hepático crónico con hipertensión portal. Colecistolitiasis

Impresión:
engrosamiento pleural nodular. Se sugiere descartar una enfermedad neoplásica Signos de dano hepático crónico con hipertensiópn portal. Colecistolitiasis.